TOMOGRAFÍA COMPUTADA DE TÓRAX
DESCRIPCIÓN DE HALLAZGOS: Examen limitado por artefacto de movimiento respiratorio hacia las bases pulmonares, lo que dificulta la visualización de los vasos pulmonares a este nivel. Adecuada opacificación de la arteria pulmonar y sus ramas. No se observan defectos de llene en el árbol arterial pulmonar compatibles con trombos. Tronco de la arteria pulmonar de calibre aumentado, mide 35 mm de diámetro. Cámaras cardíacas de tamaño aumentado, con relación VD/ VI menor a 1. Dilatación de la aorta torácica ascendente, presenta un diámetro máximo de 45 mm. Ateromatosis cálcica en aorta descendente y vasos supraaórticos. Calcificación de arterias coronarias. No se observa linfonodos mediastínicos aumentados de tamaño. Leve cantidad de líquido pericárdico. No se observa derrame pleural. Árbol traqueo-bronquial principal permeable. No se observa focos de condensación. Esqueleto torácico sin lesiones destructivas.
IMPRESIÓN: Examen sin evidencia de tromboembolismo pulmonar. Dilatación de la aorta torácica ascendente. Cardiomegalia. Dilatación de la arteria pulmonar, lo que puede estar en contexto de hipertensión pulmonar. Ateromatosis cálcica aorto-coronaria y de vasos supraaórticos.